Informe de TC de tórax
Descripción de hallazgos: Adecuada opacificación de la arteria pulmonar y sus ramas principales, no identificando defectos de llene en el árbol arterial pulmonar sugerentes de tromboembolismo. Corazón de tamaño normal, con adecuada relación las cámaras ventriculares. Tórax de configuración en pectus excavatum (índice de Haller 0,3), con el borde posterior del esternón improntando el VD. Tronco de la arteria pulmonar de calibre normal, mide 20 mm. Árbol traqueobronquial principal permeable. Opacidades bilaterales en vidrio esmerilado, siendo tenues y escasas en lóbulos superiores y zonas medias, y algo más abundantes en la periferia y aspecto posterior de ambos lóbulos inferiores, donde además se aprecian pequeños focos de relleno alveolar periféricos y bandas parenquimatosas bibasales. El compromiso pulmonar impresiona visualmente no mayor al 25%. Superficies pleurales y pericardio sin alteraciones. Aorta torácica de calibre normal. Linfonodos mediastínicos e hiliares de tamaño conservado. Esqueleto torácico sin lesiones agresivas.
Impresión: Estudio sin evidencia de tromboembolismo pulmonar. Neumonía multifocal, con patrón altamente sugerente de neumonía viral covid 19. Pectus excavatum.